TC de tórax
Antecedentes clínicos: Neumonía. Insuficiencia cardíaca.
Descripción de hallazgos: Tráquea y bronquios permeables. Extensas opacidades de relleno alveolar y vidrio esmerilado bilateral de predominio periférico, más destacadas en el pulmón izquierdo. Los lóbulos inferiores, algunos de los focos de condensación presentan respeto subpleural y un patrón perilobulillar. En los lóbulos superiores algunos focos de condensación se asocian a dilatación bronquial. Escasos engrosamiento septal en las regiones apicales. Gruesa calcificación en el lóbulo inferior derecho. No se observa derrame pleural. Aorta torácica de calibre conservado. Placas de calcio la pared aórtica y arterias coronarias. El tronco de la arteria pulmonar mide 30 mm. Corazón y corazón dentro de límites normales. No se observan adenopatías hiliares o mediastínicas. Linfonodos cervicales inferiores y axilares normales. Fractura por aplastamiento de L1. Contenido denso en la vesícula que sugiere colelitiasis. Quistes renales.
Impresión: Focos de condensación pulmonar bilaterales que pueden estar en contexto de una neumonía multifocal. La presencia de respecto subpleural y patrón perilobulillar plantea el diagnóstico diferencial con neumonía organizada primaria o concomitante. Escasos signos de edema intersticial.